Informe de TC de tórax

Descripción de hallazgos:
Traquea permeable y de grosor normal. A Derecha: Engrosamiento de la pared del bronquio principal con estenosis severa del lumen (4 mm) el cual se encuentra parcialmente ocupado por secreciones. Estenosis critica del origen del bronquio lobar medio (1 mm) Atelectasia cicatricial del LSD con oclusión completa del bronquio de este. Disminución de volumen del lóbulo medio y del lóbulo inferior asociado a bronquectasias. Áreas de condensación parcheadas, de predominio peribronquial y periférico, y pleura engrosada. En la región superior se observa una bula de 10 cm de diámetro mayor, cuyas características se mantienen respecto a examen previo. A Izquierda: Engrosamiento parietal leve del bronquio principal, que mantiene calibre normal. Estenosis critica del origen del bronquio lobar superior (1 mm) Disminución de volumen del LSI, el cual se ve mejor ventilado que en el examen previo. Asocia algunas bronquectasias y una gruesa calcificación. Lóbulo inferior izquierdo hiperinsuflado, con bronquios permeables, sin imágenes de condensación. Han desaparecido los nódulos en vidrio esmerilado sugerente de bronquiolitis descritos en examen anterior. No se observan adenopatías mediastínicas. No se observa derrame plural ni neumotórax. Corazón de tamaño normal. Mediastino desplazado a derecha.

Impresión:
Control de enfermedad de Wegener con marcado compromiso de la vía aerea, según lo descrito. Condensaciones parcheadas en pulmón derecho que pueden estar en contexto de un cuadro infeccioso agudo.